Informe de TC de tórax

Hallazgos:
Árbol traqueo bronquial principal permeable. No se observan focos de condensación. Presenta nódulos pulmonares sólidos bilaterales, los de mayor tamaño miden 7 mm en segmento anterior del LSI 6 mm en segmento posterior del LII, y 6 mm en segmento medial del LM. Nódulo en vidrio esmerilado de 5.8 mm en el segmento basal posterior derecho. Opacidades centrolobulillares agrupadas en segmento basal lateral del LID, con aspecto de foco de bronquiolitis. Opacidad en vidrio esmerilado en segmento basal lateral derecho. Superficies pleurales y pericárdicas sin alteraciones. No hay derrame pleural. Grandes vasos mediastínicos son de trayecto y calibre conservado. La aorta ascendente mide 28 mm, la descendente 21 mm y el tronco arterio pulmonar 20 mm. Adenopatía subcarinal que mide 13mm y se identifican linfonodo paraortico de 8.1 mm y linfonodo bronquial derecho de 6.1 mm que no cumplen criterios de adenopatías .No se logra determinar otros linfonodos por falta de medio de contraste. Espondilosis dorsal En el segmento VIII hepático se observa una lesión ovalada de 7 mm hipodensa.

Impresión diagnóstica:
Nódulos pulmonares de aspecto indeterminado. Foco en vidrio esmerilado y en árbol en brote en lóbulo inferior derecho con aspecto de foco infeccioso-inflamatorio. Adenopatia mediastinica Lesión hipodensa focal hepática en segmento VIII.